TOMOGRAFÍA COMPUTADA DE TÓRAX
DESCRIPCIÓN DE HALLAZGOS: Adecuado contraste de la arteria pulmonar y de sus ramas, no identificando defectos de llene que sugieran trombos. Tronco de la arteria pulmonar de calibre normal. Corazón de tamaño normal. Calcificaciones en vasos coronarios. Persiste el moderado derrame pericárdico. Aorta torácica y vasos supraaórticos con leve ateromatosis, sin cambios. Persiste el moderado derrame pleural izquierdo de similar cuantía. Se ha resuelto el derrame pleural derecho. Adenopatía hiliar izquierda de 12 mm. Vía aérea principal permeable. El foco de condensación del lóbulo inferior izquierdo ha disminuido discretamente de tamaño. No han aparecido nuevos focos de condensación. Bandas atelectásicas en el lóbulo inferior derecho. Resto del estudio sin cambios.
IMPRESIÓN: Examen sin evidencias de tromboembolismo pulmonar. Leve disminución de tamaño del foco de condensación - atelectasia del lóbulo inferior izquierdo. Moderado derrame pleural izquierdo y pericárdico, sin cambios Se ha resuelto el derrame pleural derecho.